Tomografía computada de tórax

Descripción de hallazgos:
Árbol tráqueo-bronquial principal permeable. Extenso derrame pleural derecho, loculado, con presencia de burbujas de gas, asociado a engrosamiento pleural difuso, de hasta 6 mm en pleura parietal. Este condiciona atelectasia pasiva principalmente del lóbulo medio e inferior derecho, los que presentan algunos septos interlobulillares engrosados. Escasa cantidad de derrame pleural izquierdo. Adenopatías mediastínicas parataraqueales derechas (12 mm), subcarinales (14 mm) hiliar derecha (17 mm) y pericárdicas (10mm). Grandes vasos mediastínicos de trayecto y calibre normal. La aorta ascendente mide 30 mm y el tronco de la arteria pulmonar 26 mm Corazón de tamaño normal. Litiasis renal bilateral de hasta 6 mm, no obstructivas.

Impresión:
Extenso derrame pleural derecho loculado, sugerente de empiema. Escasa cantidad de derrame pleural izquierdo. Linfoadenopatías inespecíficas. Nefrolitiasis bilateral, no obstructivas.